Hallazgos: Examen técnicamente limitado por artefactos de movimiento. Vía aérea principal permeable. Gruesa banda atelectásica en el lóbulo inferior izquierdo. Bandas atelectásicas en lóbulo superior derecho, lóbulo medio y lóbulos inferiores, de aspecto crónico. Nódulos pulmonares sólidos bilaterales, estables en número y tamaño. No se observa derrame pleural. Grandes vasos mediastínicos de calibre conservado. Ateromatosis aórtica. Corazón de tamaño normal. No se observa derrame pericárdico. Calcificaciones parietales coronarias Linfonodos mediastínicos de tamaño normal. Cambios post quirúrgicos en esófago distal. Esqueleto torácico sin lesiones destructivas o traumáticas.
Impresión: Atelectasias basales bilaterales, más evidente en el lado izquierdo. Nódulos pulmonares bilaterales, estables. Ateromatosis aórtica y coronaria.